Hallazgos: Derrame pleural izquierdo de moderada cuantía, sin evidencias de loculaciónv y con densidad cercana al agua. Discreto engrosamiento de la pleura parietal en el sector basal y posterior. Condensación que compromete los segmentos basales del lóbulo inferior izquierdo. Banda atelectásica basal derecha. No se identifica neumotórax. Aorta torácica, arteria pulmonar y troncos arteriales supraaórticos de calibre conservados y permeables. Corazón de tamaño normal sin derrame pericárdico. No se identifican linfoadenopatías mediastínicas mayores a 10 mm.
Impresión: Moderado derrame pleural izquierdo (3 cm de espesor), sin evidencias de loculación y con discreto aumento de grosor de la pleural parietal. Condensación parcial del lobulo inferior izquierdo posiblemente por atelectasia pasiva secundaria al derrame.